Tomografía computada de tórax

Hallazgos:
Tubo de traqueostomía a 31 mm de la carina. Bronquios principales permeables. Neumotórax derecho moderado - severo con atelectasia pulmonar ipsilateral que desplaza al mediastino hacia contralateral, de discreta menor cuantía del estudio previo, mostrando reexpansión parcial del parénquima pulmonar. No se aprecian colecciones mediastínicas ni neumomediastino. Tubo de drenaje pleural posicionado en hemitórax superior derecho, sin variación significativa en su ubicación con respecto a estudio anterior Disminución significativa de los focos de vidrio esmerilado parcheado y áreas de ocupación del espacio aéreo en este control. Superficies pleurales y pericardio sin alteraciones. No se observa derrame pleural. En mediastino no se observan linfonodos aumentados de tamaño, colecciones ni cambios significativos de atenuación del tejido adiposo. Grandes vasos mediastínicos de calibre normal. Leve menor enfisema de partes blandas de la pared torácica con respecto a estudio previo. Sonda enteral cursando por esófago avanzada hacia el abdomen. Cateter venoso subclavio derecho con extremo distal en vena cava superior. Resto del examen sin cambios significativos.

Impresión diagnóstica:
Neumotórax derecho moderado-severo con atelectasia derecha asociada, de leve menor magnitud que en estudio previo, demostrando reexpansión parcial pulmonar. Leve menor enfisema de las partes blandas de la pared torácica. Disminución significativa de las opacidades en vidrio esmerilado y de las condensaciones respecto a examen anterior. Resto del examen sin cambios significativos.